Hallazgos:
Árbol tráqueo-bronquial principal permeable. Traquea aumentada de calibre. Pulmones bien insuflados, con imágenes sugerentes de enfermedad pulmonar intersticial fibrosa caracterizada por panalización, opacidades reticulares, un tenue vidrio esmerilado y bronquiolectasias por tracción, de predominio periférico subpleural y sin un claro gradiente apico basal, con compromiso de lóbulos superiores. Llama la atención la presencia de opacidades periféricas pleuro-pulmonares en ambos lóbulos superiores y bronquiectasias centrales bilaterales. Se aprecian dos nodulos solidos de 4 mm en el segmento superior del LID y en el segmento anterior del LSI. No se observa derrame pleural. No se observan linfonodos mediastínicos mayores a 10 mm. Linfonodos hiliar derecho y pretraqueal calcificados. Corazón de tamaño normal. Grandes vasos mediastínicos de trayecto y calibre normal. Calcificaciones aorticas parietales. Cambios degenerativos de columna dorsal.

Impresión:
Los hallazgos descritos en lóbulos superiores son sugerentes de fibroelastosis pleuropulmonar. Los hallazgos descritos son sugerentes de enfermedad pulmonar intersticial fibrosa con un patrón posible UIP, de predominio en lóbulos inferiores. Pequeños nódulos pulmonares sólidos en el LID y LSI de naturaleza indeterminada.